INFORME DE TC DE TÓRAX
HALLAZGOS: Vía aérea principal permeable. Enfisema centrolobuillar moderado sin cambios. Los nódulos en vidrio esmerilado del segmento posterior del lóbulo superior derecho no presentan cambios significativos en densidad y tamaño (imágenes 79 y 91). El nódulo sólido de 5 mm del LID no ha variado de tamaño (imagen 159). No han aparecido otros nódulos sospechosos. Grandes vasos mediastínicos de calibre y trayecto conservado. Placas de ateromas cálcicos en el arco aórtico. Corazón de tamaño normal. Persiste el nódulo de 18 mm , parcialmente calcificado, en la pared anterior del atrio izquierdo. No se identifican adenopatías hiliares, mediastínicas ni axilares. Tiroides de tamaño normal con nódulos a derecha. Reservorio de quimioterapia en la región pectoral derecha, con catéter con extremo distal en VCS.
IMPRESIÓN: Estabilidad de los nódulos pulmonares respecto a estudio previo. Nódulo sólido de la aurícula izquierda sin cambios. Moderado enfisema pulmonar centrolobulillar.